TC de tórax
Hallazgos: Árbol tráqueo-bronquial principal permeable. Parénquima pulmonar sin imágenes de condensación ni nódulos mayores a 4mm. Pequeño quiste de 4 mm paracisural derecho, posiblemente enfisematoso. Superficies pleurales y pericardio sin alteraciones. Grandes vasos mediastínicos de trayecto y calibre normales. Corazón de tamaño normal. No se observa linfonodos mediastínicos aumentados de tamaño. Esqueleto torácico sin lesiones óseas destructivas. Tiroides difusamente aumentada de tamaño.
Impresión: Bocio difuso.